TOMOGRAFÍA COMPUTADA DE TÓRAX

HALLAZGOS:
Árbol traqueo-bronquial principal permeable. Bronquiectasias cilíndricas en el segmento posterior del lóbulo superior derecho, lóbulo medio, língula y segmentos basales de ambos lóbulos inferiores, con signos de impactación mucosa, sin cambios respecto a estudio previo. Nódulos centrilobulillares mal definidas en regiones descritas y pequeño área de condensación en língula, sin variaciones. Nódulo sólido de 5 mm en el segmento anterior del lóbulo superior izquierdo, sin cambios. Superficies pleural y pericárdica sin alteraciones. Corazón tamaño normal. Grandes vasos mediastínicos de calibre y trayecto conservado. Ateromatosis cálcica aortocoronaria. Reservorio de quimioterapia en región pectoral derecha, con extremo distal en vena cava superior. No se observan linfonodos mediastínicos aumentados de tamaño. No se observan lesiones óseas traumáticas ni destructivas. Gran hernia hiatal, con ascenso del fondo y parte del cuerpo gástrico al tórax, sin cambios.

IMPRESIÓN DIAGNÓSTICA:
Examen sin evidencias de diseminación. Bronquiectasias y cambios inflamatorios de vía aérea pequeña bilaterales, sin variación. Ateromatosis aortocoronaria. Hernia hiatal.